Tomografía computada de tórax

Hallazgos:
Árbol traqueo-bronquial principal permeable. Masa del LII, de bordes irregulares, actualmente mide 54 x 60 x 36 (previamente 27 mm en su eje mayor), contacta la pleura y al pericardio en su aspecto lateral y amputa estructuras bronquiales y vasculares de los segmentos basal lateral y anteromedial, con atelectasia distal asociada. Esta masa pulmonar se extiende hacia el hilio y al mediastino, en continuidad con una extensa masa adenopática, que engloba las arterias pulmonares, el arco aórtico y la vena cava inferior, así como la tráquea, el esófago y los bronquios principales y se extiende hacia anterior, contactando el borde posterior del esternón, todo de mayor tamaño que en examen previo, también se extiende discretamente el hilio pulmonar derecho. Además se reconoce algunas adenopatías cervicales inferiores, en cadenas mamarias, paraaórticas, paraesofágicas y retrocrurales, de leve mayor tamaño. Nódulos de 3 mm en el segmento lateral del LSD (Imagen 122), subpleural derecho de 3 mm (Imagen 74) y de 3 mm en el segmento apicoposterior izquierdo (Imagen 56), presentes en estudio previo, sin variaciones significativas de tamaño. Focos de atenuación en vidrio esmerilado peribronquial en lóbulo medio. No se observa derrame pleural. Corazón de tamaño normal. Moderado derrame pericárdico, mayor que en estudio previo. Grandes vasos mediastínicos permeables. Leve dilatación de arterias bronquiales. Lesión osteoblástica de la apófisis espinosa de T3, presente en estudio previo. No se observa fracturas. Cambios post quirúrgicos mamarios izquierdos. Pequeños nódulos tiroideos.

Impresión:
Masa del LII y masa de partes blandas mediastínica e hiliar bilateral de aspecto neoplásico, según lo descrito, de significativo mayor tamaño que en examen previo, asociada a adenopatías cervicales inferiores y mediastínicas. Moderado derrame pericárdico, de mayor cuantía. Nódulos pulmonares, sin variación significativa de tamaño. Lesión osteoblástica vertebral dorsal, de aspecto secundario. Foco de vidrio esmerilado en lóbulo medio, inespecífico, pudiera ser inflamatorio. Nódulos tiroideos.